TOMOGRAFÍA COMPUTADA DE TÓRAX
DESCRIPCIÓN DE HALLAZGOS: Árbol traqueo bronquial principal permeable. No se observan imágenes de condensación. Pequeño nódulo en vidrio esmerilado, del segmento apical del lóbulo superior derecho de 5 mm (imagen 33), sin cambios respecto a examen anterior. Nódulo calcificado ápico - posterior del LSI y nódulo parcialmente calcificado de 5 mm en segmento basal lateral del LID (Imagen 128). Pequeños nódulos pulmonares de 4 mm en los segmento lingular superior (imagen 71) y lateral del LII (imagen 107), sin cambios. Superficies pleurales y pericardio sin alteraciones. Corazón de tamaño normal. Grandes vasos mediastínicos de calibre y trayecto conservado. No se observan linfonodos en el mediastino aumentado de tamaño. Esqueleto torácico sin lesiones destructivas. Reservorio de quimioterapia sobre el pectoral mayor, con catéter cuyo extremo distal se encuentra en vena braquiocefálica.
IMPRESIÓN: Pequeños nódulos pulmonares sin cambios significativos respecto a estudio previo.